Tomografía computada de tórax
Hallazgos: Vía aérea principal permeable. No se observa focos de condensación ni nódulos pulmonares sospechosos. Tampoco se identifica signos de enfermedad intersticial. Cisura accesoria que en el lóbulo superior izquierdo, como variante anatómica. Superficie pleural lisa, sin derrame. Leve engrosamiento pleuroparenquimatoso apical bilateral, algo mayor a derecha. Grandes vasos mediastínicos permeables y de calibre conservado. Corazón de tamaño normal. No se observa adenopatías. Pequeño nódulo hipodenso en el plano adiposo subcutáneo de la región cervical inferior de la línea media, de 6 mm, sin alteraciones del tejido circundante, inespecífico. Esqueleto torácico sin lesiones traumáticas o infiltrativas.
Impresión: Sin hallazgos de significado patológico.